Informe de TC de tórax

Hallazgos:
Vía aérea principal permeable. No se observa focos de condensación ni nódulos pulmonares de carácter sospechoso. Superficie pleural lisa, sin derrame. Tiroides aumentada de tamaño, a expensas de un nódulo heterogéneo en el lóbulo derecho de 21 mm. Grandes vasos mediastínicos permeables y de calibre normal. Corazón de tamaño normal, no se observa derrame pericárdico. No se observa adenopatías mediastínicas, hiliares ni axilares. Esqueleto torácico sin lesiones destructivas.

Impresión:
Bocio nodular.